Hallazgos:
Árbol traqueo bronquial principal permeable. Parénquima pulmonar con estructura conservada, sin focos de condensación. Áreas de menor atenuación parchadas que dan apariencia en mosaico. Nódulo calcificado de 4 mm, en segmento lingular superior, sugerente de granuloma. Superficies pleurales sin alteraciones. Grandes vasos mediastínicos de calibre normal. Calcificaciones parietales aórticas. No se observan defectos de llene en la arteria pulmonar ni de sus ramas pulmonares. Corazón de tamaño normal. Pericardio sin alteraciones. No se observan Linfonodos mediastínicos mayores a 10 mm. Riñones con imágenes cicatriciales, sugerentes de procesos inflamatorios antiguos. Quistes renales bilaterales. Se observan tres imágenes de cálculos en riñón derecho, el mayor de 4 mm.

Impresión:
Examen sin signos de tromboembolismo actual. Atenuación pulmonar en mosaico, puede reflejar atrapamiento aereo. Quistes renales bilaterales. Litiasis renal derecha. Ateromatosis cálcica aórtica.